Informe de TC de tórax
Hallazgos: Árbol traqueo bronquial principal permeable. No se observan imágenes de condensación ni nódulos. Disminución difusa del volumen del pulmón izquierdo. Engrosamiento pleural izquierdo, principalmente en su aspecto súpero lateral, asociado a gruesas calcificaciones, de aspecto secuelar. Pericardio sin alteraciones. Corazón de tamaño normal. Grandes vasos mediastínicos de tamaño y trayecto conservado. No se observan linfonodos mediastínicos aumentados de tamaño. Esqueleto torácico sin lesiones traumáticas ni destructivas.
Impresión: No hay evidencias de diseminación de primario conocido en el tórax. Disminución de volumen del pulmón izquierdo, asociado a engrosamiento pleural y calcificaciones de aspecto secuelar.